Tomografía computada de tórax
Descripción de hallazgos: Examen técnicamente adecuado, con buena opacificación de la arteria pulmonar y sus ramas. Se observan defectos de llene centrales bilaterales, que comprometen las ramas para los segmentos del lóbulo superior, medio e inferior derechos y Lóbulo superior, língula y lóbulo inferior izquierdo. Tronco de la arteria pulmonar de 24 mm de diámetro. Cámaras cardiacas presentan una relación VD/VI > 1. Grandes vasos mediastínicos sin alteraciones. No se observan linfonodos mediastínicos aumentados de tamaño. Superficies pleurales y pericardio sin alteraciones. Árbol traqueo-bronquial principal permeable. Focos de relleno alveolar periféricos, cuneiformes, en los segmentos basales de ambos lóbulos inferiores, mayor a derecha, y en el segmento posterior del lóbulo superior derecho, sugerentes de infartos pulmonares. Esqueleto torácico sin lesiones traumáticas ni infiltrativas evidentes.
Impresión: Tromboembolismo pulmonar agudo bilateral, con signos de sobrecarga ventricular derecha. Focos de relleno alveolar bibasales, compatibles con infartos pulmonares asociados.